DESCRIPCIÓN DE HALLAZGOS:
La masa sólida heterogénea en el espesor del tejido celular subcutáneo de la región dorsal lateral derecha, ha aumentado de tamaño significativamente, actualmente mide 81 x 68 mm de diámetro mayor (antes 62 x 38 mm), con signos que sugieren invasión del plano muscular subyacente y extensión hacia la superficie del plano cutáneo. No se observan colecciones asociadas. No se observa compromiso óseo escapular. Restante esqueleto torácico sin lesiones infiltrativas evidentes. Adenopatías axilares derechas con centro hipodenso que también han aumentado de tamaño respecto a estudio previo, a modo de ejemplo la adenopatía de mayor tamaño que medía 36 mm, actualmente mide 45 mm en el mismo eje. Vía aérea principal permeable. No se observa imágenes de condensación ni han aparecido nódulos pulmonares sospechosos. Superficies pleurales y pericardio sin alteraciones. Corazón de tamaño normal. Grandes vasos mediastínicos de calibre y trayecto conservados. No se identifican linfonodos mediastínicos aumentados de tamaño. Reservorio de quimioterapia en región pectoral derecha, con extremo distal en vena cava superior.

IMPRESIÓN:
Significativa aumento de tamaño de la masa neoplásica subcutánea dorsal derecha y de las adenopatías axilares ipsilaterales.